Hallazgos: Examen técnicamente adecuado, con buena opacificación de la arteria pulmonar y sus ramas. Defectos de llene luminal de las ramas de la arteria pulmonar izquierda para los segmentos posterobasal y basal anteromedial. Tronco de la arteria pulmonar de 32 mm de diámetro. Cámaras cardiacas de tamaño conservado, con relación VD/VI < 1. Dilatación aneurismática de la aorta ascendente distal al seno de Valsalva, que alcanza 44 mm de calibre. Leve ateromatosis calcificada de aorta y vasos supraaórticos. Restantes grandes vasos mediastínicos sin alteraciones. No se observan linfonodos mediastínicos aumentados de tamaño. Superficies pleurales y pericardio sin alteraciones. Árbol traqueo-bronquial principal permeable. Pulmones sin imágenes de condensación ni nódulos mayores de 4 mm. Atelectasia parcial de ambos lóbulos inferiores. Pequeño quiste pulmonar basal izquierdo. Esqueleto torácico sin lesiones traumáticas ni infiltrativas evidentes. Nódulo tiroideo derecho de 25 mm.
Impresión: Hallazgos compatibles con tromboembolismo pulmonar agudo de ramas segmentarias de la arteria pulmonar izquierda, sin signos de sobrecarga del VD ni imágenes de infarto-hemorragia pulmonar. El aumento del calibre del tronco de la arteria pulmonar puede estar en contexto de hipertensión pulmonar. Dilatación aneurismática de la aorta ascendente. Atelectasia parcial de lóbulos pulmonares inferiores. Nódulo tiroideo derecho.